Tomografía computada de tórax

Hallazgos:
Arbol traqueo-broqueal permeable. Pulmones insuflados, sin imágenes de condensación ni nódulos sospechosos. Superficies pleurales y pericardio sin lesiones Corazón de tamaño normal. Grandes vasos mediastínicos de trayecto y calibre normales. El tronco de la arteria pulmonar mide 26 mm. y la aorta ascendente mide 30 mm. No se observan linfonodos mediastínicos aumentados de tamaño Esqueleto torácico sin alteraciones destructivas.

Impresión diagnóstica:
Examen sin hallazgos patológicos.